TC de tórax
Hallazgos: Examen técnicamente adecuado, con buena opacificación de la arteria pulmonar y sus ramas. No se observan defectos de llene en el árbol arterial pulmonar compatibles con trombos. Tronco de la arteria pulmonar de 22 mm de diámetro. Cámaras cardíacas de tamaño conservado, con relación VD/VI menor a 1. Leve cantidad líquido pericárdico. Grandes vasos mediastínicos sin alteraciones. No se observa linfonodos mediastínicos aumentados de tamaño. Mínimo derrame pleural derecho. Vía aérea central permeable. Pequeños focos parcheados en vidrio esmerilado de distribución bilateral peribronquial, centrolobulillares, de predominio bibasal y en zonas de declive. Atelectasias basales posteriores. Fractura de los cuerpos vertebrales y los elementos posteriores de T1 y T2, conocida. No han aparecido nuevas lesiones óseas de carácter destructivo.
Impresión: Examen negativo para tromboembolismo pulmonar. Opacidades en vidrio esmerilado peribronquiales bibasales, de aspecto inflamatorio. Pueden estar relacionadas con aspiración.